Hallazgos: Vía aérea principal permeable. Ha aumentado de tamaño el foco de condensación en el segmento anterior del lóbulo superior izquierdo. Han aumentado las imágenes nodulares y el engrosamiento septal distal asociado en el mismo lóbulo. Opacidad nodular de 6 mm en el segmento anterior del lóbulo superior derecho de mayor tamaño que en examen previo. Atelectasias subsegmentarias en los lóbulos inferiores. Ha aparecido leve derrame pleural izquierdo y laminar a derecha. No se observa neumotórax. Grandes vasos mediastínicos de calibre normal. Corazón de tamaño normal, con extensas calcificaciones en arterias coronarias. Linfonodos mediastínicos y cervicales inferiores levemente aumentados de tamaño, sin cambios. Aumento de volumen de la región supraclavicular y cervical inferior derecha sin cambios. Pequeña hernia hiatal por deslizamiento.
Impresión: Aumento de tamaño del foco de condensación en el lóbulo superior izquierdo. Engrosamiento intersticial en el LSI adyacente a la condensación, mayor que en examen previo, que corresponde a edema intersticial o infiltración linfática. Opacidad nodular del lóbulo superior derecho, de mayor tamaño que en examen previo, posiblemente de naturaleza infecciosa. Derrame pleural leve izquierdo y laminar derecho de reciente aparición. Linfonodos mediastínicos y cervicales inferiores levemente aumentados de tamaño. Resto del examen sin cambios significativos.